TC de tórax
Hallazgos: Árbol traqueo-bronquial principal permeable. Pulmones adecuadamente insuflados, sin imágenes de condensación ni nódulos. Pequeña área en vidrio esmerilado basal derecho. Superficies pleurales y pericardio sin alteraciones. Corazón de tamaño normal. Grandes vasos mediastínicos de trayecto y calibre normales. No se observan linfonodos mediastínicos mayores de 10 mm de diámetro menor. Esqueleto torácico sin lesiones.
Impresión: Pequeño área en vidrio esmerilado basal derecho, que puede corresponder a fenómenos hipoventilatorios.